Hallazgos: Vía aérea principal permeable. Leve dilatación bronquial difusa. No se observa condensaciones ni nódulos pulmonares de carácter sospechoso. No se observa derrame pleural. Superficie pleural lisa. Grandes vasos mediastínicos de calibre conservado. Corazón de tamaño normal. Calcificaciones en arterias coronarias. No se observa derrame pericárdico. Linfonodos mediastínicos de tamaño normal. Esqueleto torácico sin lesiones traumáticas o infiltrativas.
Impresión diagnóstica: Sin evidencias de diseminación secundaria. Ateromatosis coronaria.